Informe de TC de tórax

Descripción de hallazgos:
Árbol tráqueo-bronquial principal permeable. Nódulo adosado a la superficie pleural de 6 mm de diámetro en el segmento lateral del lóbulo medio. Imágenes aisladas de enfisema centro-lobulillar. Árbol tráqueo-bronquial principal permeable. No se observa linfonodos mediastínicos aumentados de tamaño. Escasas placas calcificadas en las paredes aórticas. Cámaras cardíacas de tamaño normal.

Impresión diagnóstica:
Escaso enfisema centro-lobulillar. Nódulo adosado en el lóbulo medio. Por su aspecto posiblemente corresponde a un linfonodo intrapulmonar.